Descripción de hallazgos: Vía aérea principal permeable. Gran divertículo traqueal posterolateral derecho, con algunas secreciones, sin signos de complicación. Dilatación bronquial cilíndrica difusa bilateral, mayor en las bases y a derecha. No se observa focos de condensación. Nódulo pulmonar sólido periférico ubicado en la unión entre los segmentos superior y basal posterior del lóbulo inferior derecho, que ha aumentado significativamente de tamaño, tiene márgenes lobulados, algunos espiculados, contacta la superficie pleural, mide 13 x 28 x 30 mm. No se observaron nuevos nódulos. Leve engrosamiento septal y vidrio esmerilado periférico en el lóbulo inferior derecho, inespecífico, sin variaciones. Grandes vasos mediastínicos de calibre normal. Escasas calcificaciones en aorta descendente. Corazón de tamaño normal. No se observa derrame pericárdico. Hernia hiatal por deslizamiento. No se observa derrame pleural. Tampoco adenopatías, según criterio de tamaño. No se identificaron lesiones óseas de carácter agresivo. Nódulo suprarrenal izquierdo con caracteres de adenoma, de 30 mm, sin cambios.
Impresión: Nódulo pulmonar del lóbulo inferior derecho, altamente sospechoso de lesión neoplásica. Bronquiectasias bilaterales. Ateromatosis aórtica. Hernia hiatal.